Tomografía computada de tórax

Hallazgos:
Tráquea y bronquios de calibre normal. Secreciones traqueales. Derrame pleural bilateral leve. Atelectasia de segmentos basales de los lóbulos inferiores. No se identifica en áreas de condensación ni lesiones nodulares pulmonares sospechosas. Corazón aumentado de tamaño. Calcificaciones en el anillo mitral. Arteria pulmonar de calibre normal, con escasas calcificaciones en la raíz. Aorta de calibre y trayecto normales. No se identifica adenopatías mediastínicas ni axilares. No se identifica lesiones óseas destructivas. Leves cambios degenerativos de la columna dorsal.

Impresión:
Derrame pleural bilateral leve. Cardiomegalia. Leve ateromatosis aórtica.